Tomografía computada de tórax
Hallazgos: Se logra adecuado contraste de aorta y ramas principales. Se observa flap intimal desde istmo hasta el nivel del origen de la arteria mesentérica superior, determinando lumen falso con un pequeño trombo periférico sin relación con puntos de entrada. El diámetro máximo de la aorta descendente es de 45 mm, sin cambios al comparar con estudio anterior Lumen verdadero con diámetro mínimo de 1.4 cm. Punto de entrada 3.8 cm distal a origen de arteria subclavia izquierda y punto de reentrada a nivel del origen del arteria mesentérica superior. Todas las ramas principales con origen el lumen verdadero. Calcificaciones aórticas parietales, de mayor magnitud en origen de arteria mesentérica superior y tronco celiaco, sin determinar estenosis. Pulmones adecuadamente insuflados. No se observan imágenes de condensación. Nódulo de 5 mm en segmento posterior de LSD. Nódulo paracisural de 7 mm en segmento medial de LM. Nódulo de de 2 mm en segmento posterior de LID. Nódulo de 6 mm en segmento inferior lingular de LSI. Dos nódulos de 2 mm en segmento lingular superior. Cinco nódulos en segmentos basales LII de hasta 4 mm Contornos hiliares y mediastínicos sin alteraciones. No se observa derrame pleural ni neumotórax. Silueta cardiaca de tamaño normal.
Impresión diagnóstica: Disección aórtica tipo Stanford B sin cambios significativos al comparar con estudio anterior con diámetro maximo de aorta descendente de 45 mm. Nódulos pulmonares de naturaleza indeterminada, sin cambios.